Informe de TC de tórax
Hallazgos: Árbol traqueo-bronquial principal permeable. No se observa imágenes de condensación. Han aparecido un nódulo pulmonar en el segmento lingular inferior de 3 mm (imagen 146), otro nódulo pulmonar sólido periférico en el segmento anterior del lóbulo superior derecho (imagen 90) de 4 mm y otro en el segmento posterior del LSD (imagen 46), mide 5 mm. Cambios post-quirurgicos pulmonares izquierdos, en relación a resección de nódulos pulmonares visualizados en estudio previos. Tejido de partes blandas de 6 mm de espesor en relación al plano de sutura del lóbulo inferior izquierdo, inespecífico. No se observa derrame pleural ni pericárdico. Corazón de tamaño normal. Grandes vasos mediastínicos de trayecto y calibre normales. Escasas calcificaciones parietales en el arco aórtico. No se observa adenopatías por criterio de tamaño. Signos de hiperplasia tímica. Reservorio de quimioterapia sobre el musculo pectoral mayor izquierdo, con extremo distal de catéter en vena innominada. Esqueleto torácico sin evidencia de lesiones destructivas. Secuela de fractura del sexto arco costal izquierdo.
Impresión diagnóstica: Aparición de tres pequeños nódulos pulmonares, según lo descrito.